TC de tórax
Hallazgos: Tráquea permeable, con secreciones en su interior. Enfisema panlobulillar bilateral, con bulas bilaterales, la mayor de 8 cm, en el lóbulo superior izquierdo. La consolidación del LII ha disminuido de volumen, y actualmente se delimitan mejor colecciones intra parenquimatosas hidroaéreas que comprometen fundamentalmente el segmento superior. Vasos y bronquios segmentarios del lóbulo comprometido se ven permeables. Espacios enfisematosos en el espesor de esta consolidación, algunos de contenido líquido. Corazón de tamaño normal. Grandes vasos mediastínicos de calibre y trayecto normales. Placas ateromatosas mixtas aórticas Se ha retirado el catéter venoso central yugular derecho, se observa un defecto de llene lineal no oclusivo en la vena yugular y tronco venoso braquio cefálico derecho, compatible con un trombo. El tronco de la arteria pulmonar mide 25 mm, con una relación VD/VI, menor a 1. Adenopatías paratraqueales izquierda y subaortica, levemente de menor tamaño, en comparación a examen previo. Sonda enteral con su extremo distal infradiafragmático. Fracturas antiguas consolidadas en los arcos posteriores de 9, 10 y 11 costillas. Esqueleto torácico sin lesiones infiltrativas evidentes.
Impresión: Neumonía lobar del lóbulo inferior, con colecciones liquidas, que pueden corresponder a bulas infectadas o áreas de necrosis, que han disminuido de tamaño. Adenopatías mediastínicas de menor tamaño en comparación a examen previo. Enfisema panlobulillar. Trombo no oclusivo en la vena yugular y tronco venoso braquiocefálico derecho. Ateromatosis aórtica.